Descripción de hallazgos:
Vía aérea principal permeable. Leve enfisema paraseptal. Atelectasia subsegmentaria del lóbulo inferior izquierdo, asociada a ascenso del hemidiafragma ipsilateral. Nódulo sólido de 4 mm apicoposterior izquierdo (imagen 65). No se observa focos de condensación. Superficies pleurales sin alteraciones. Corazón de tamaño normal. Calcificaciones coronarias. No se observa derrame pericárdico. Grandes vasos mediastínicos de trayecto y calibre normal. No se observa linfonodos aumentados de tamaño. Esqueleto torácico sin lesiones de aspecto agresivo. Secuela de fractura del segunda arco costal izquierdo. En porciones visibles del abdomen se observa lesiones hipodensas hepática de 7 mm renales bilaterales de hasta 12 mm y esplénica de 11 mm.

Impresión diagnóstica:
Leve enfisema pulmonar. Ascenso del hemidiafragma izquierdo con atelectasia subsegmentaria del lóbulo inferior izquierdo. Pequeño nódulo pulmonar izquierdo (Lung-RADS 2). Ateromatosis coronaria. Lesiones focales hepática, renales y esplénica, de aspecto quístico.